Tomografía computada de tórax

Hallazgos:
Vía aérea principal permeable. No se observa focos de condensación. Enfisema centrolobulillar bilateral, de predominio en los lóbulos superiores. El nódulo sólido del segmento apicoposterior del lóbulo superior izquierdo ha aumentado significativamente de tamaño, actualmente mide 26 x 19 mm y contacta la superficie pleural (previamente medía 14 x 12 mm. ). Pequeño nódulo pulmonar de 2 mm en la periferia del lóbulo superior derecho. No se observa derrame pleural ni neumotórax. La masa del mediastino superior izquierdo también ha aumentado significativamente de tamaño, extendiéndose hacia la superficie pleural apical y mediastínica del lóbulo superior, envuelve las estructuras vasculares circundantes, las que se encuentran permeables, con disminución de calibre de la arteria subclavia; mide aproximadamente 78 x 55 mm en sus mayores dimensiones en el plano axial. Aorta torácica permeable de calibre conservado, con placas de ateroma parcialmente calcificadas parietales y en troncos supraaórticos. El tronco de la arteria pulmonar mide aproximadamente 31 mm. Corazón de tamaño conservado. Calcificaciones en arterias coronarias. Linfonodos mediastínicos sin cambios significativos. Catéter yugular derecho con extremo en aurícula derecha. Nódulo hipodenso tiroideo derecho de 9 mm. Nódulos suprarrenales bilaterales, el mayor a izquierda de 22 mm.

Impresión diagnóstica:
Nódulo sólido y masa mediastínica superior a izquierda de significativo mayor tamaño respecto a estudio previo. Enfisema pulmonar. Aumento de calibre de la arteria pulmonar. Ateromatosis cálcica aórtica, de troncos supraaórticos y arterias coronarias.